Hallazgos: Árbol traqueo bronquial permeable. Bronquiectasias en el segmento anterior del LSI y lóbulo medio, con atelectasias subsegmentarias. No se observa focos de condensación. Los nódulos pulmonares descritos previamente, uno de 3 mm en segmento apical del LSD (imagen 61) y otro de 4 mm subpleural en el segmento apicoposterior del LSI (imagen 50), este último con tenue calcificación, no muestran cambios significativos de tamaño. No han aparecido nuevos nódulos pulmonares mayores de 4 mm. No se observa derrame pleural. Pericardio fino. Corazón de tamaño normal. Calcificaciones en vasos coronarios. Stent coronario en DA. Grandes vasos mediastínicos de calibre y trayecto conservados. Calcificaciones parietales en vasos supraaórticos y aorta. Como variante la AC común izquierda se origina en tronco braquiocefálico. No se observa linfonodos mediastínicos aumentados de tamaño. Linfonodo periesofágico es de 6 mm, sin cambios. No se identifican lesiones infiltrativas ni destructivas evidentes en el esqueleto torácico. Cambios degenerativos en columna dorsal. Nódulo tiroideo derecho de 6mm, calcificado, sin cambios.
Impresión: Pequeños nódulos pulmonares sin variaciones respecto a estudios previos disponibles. Ateromatosis aortocoronaria y de vasos supraaórticos. Nódulo tiroideo derecho, sin cambios. Bronquiectasias.